Descripción de hallazgos: Árbol traqueo-bronquial principal permeable. Masa pulmonar subpleural de 47 x 24 x 29 mm ubicada en el segmento basal posterior del lóbulo inferior derecho, que oblitera un bronquio subsegmentario y determina engrosamiento pleural y derrame laminar adyacente. Nódulo pulmonar sólido espiculado peribroncovascular de 16 mm en el segmento posterior del lóbulo superior derecho, de mayor tamaño en comparación a estudio previo. Nódulo pulmonar sólido espiculado de 9 mm en el segmento anterior del lóbulo superior derecho, no visualizado en estudio previo. Ha aparecido engrosamiento septal liso del segmento basal medial y anterior del lóbulo inferior derecho. No se observa imágenes de condensación pulmonar. Superficies pleurales y pericardio sin alteraciones. Corazón de tamaño normal. Ateromatosis cálcica coronaria. Grandes vasos mediastínicos de trayecto y calibre normales. Ateromatosis cálcica aórtica. Adenopatías hiliar derecha y del ligamento pulmonar derecho, de hasta de 10 mm. Foco esclerótico en el aspecto posterior del noveno arco costal izquierdo, inespecífico, sin cambios. Escoliosis dorsal dextroconvexa. Espondilosis dorsal. No se observa lesiones óseas infiltrativas. Gastrostomía in situ.
Impresión: La masa y los nódulos pulmonares derechos presentan aumento de tamaño en comparación al estudio previo. Adenopatías hiliares derechas. Engrosamiento septal focal en el lóbulo inferior derecho, que puede corresponder a linfangitis carcinomatosa. Ateromatosis aortocoronaria.